Tomografía computada de tórax
Hallazgos: Árbol tráqueo bronquial principal permeable. Bronquiectasias quísticas y enfisema centro lobulillar del lóbulo superior izquierdo, sin cambios respecto a examen previo. Focos de fibrosis y atelectasias subsegmentarias asociado a algunos fenómenos de bronquiectasias de predominio basal derecho, sin cambios con respecto a examen previo. Se han hecho evidentes algunas opacidades nodulares que están de mayor tamaño que en estudio anterior, por ej una en el LSD que medía 5 mm, mide 8 mm y otra cercana a la cisura a derecha de 5 también mide 8 en este control. Nódulos pulmonares previamente descritos aumentados de tamaño respecto al examen previo. Corazón de tamaño normal. No se observa derrame pericárdico. Vasos mediastínicos de trayecto normal. El tronco de la arteria pulmonar se encuentra aumentado de calibre hasta 31 mm, sin cambios respecto a examen previo. Catéter venoso central de reservorio con extremo distal en el tronco braquiocefálico izquierdo. No se observan linfonodos mediastínicos aumentados de tamaño. No se observa derrame pleural. Pequeña hernia hiatal, sin cambios. Esqueleto torácico sin lesiones destructivas.
Impresión diagnóstica: Aumento de tamaño de algunos de los nódulos pulmonares. Enfisema pulmonar y bronquiectasias quísticas del lóbulo superior izquierdo, sin cambios. Cambios pulmonares fibroticos inespecificos. Leve aumento de tamaño del tronco de la arteria pulmonar, sin cambios.